Informe de TC de tórax
Descripción de hallazgos: Árbol traqueo-bronquial principal permeable. Traqueostomía con extremo distal a 45 mm de la carina. Bandas parenquimatosas retráctiles del lóbulo superior derecho, en relación al trayecto del tubo de drenaje pleural retirado, de menor grosor y tamaño. Persisten algunas bandas atelectásicas lingulares y en LID. No han aparecido nuevas opacidades pulmonares. No se observa neumotórax ni derrame pleural. Han disminuido la densidad del tejido adiposo del mediastino visceral y posterior. No se observa colecciones ni neumomediastino. No se identifican linfonodos mediastínicos aumentados de tamaño. Se ha retirado la sonda enteral. Catéter yugular izquierdo con extremo distal insinuado en vena cava superior. Resto sin cambios.
Impresión: Resolución casi completa de los cambios inflamatorios mediastínicos. Resto sin cambios significativos.